Informe de TC de tórax

Antecedentes:
Síndrome nefrótico. Obs neo oculto.

Descripción de hallazgos:
Tráquea y bronquios permeables. No se observan focos de condensación o nódulos sospechosos. Derrame pleural bilateral moderado, homogéneo, sin signos de loculación. Atelectasia pasiva del parénquima pulmonar adyacente. Aorta torácica y arteria pulmonar de calibre conservado. Corazón de tamaño normal. Linfonodos mediastínicos de tamaño normal. Linfonodo hiliar derecho prominente, mide 6 mm. Linfonodos cervicales inferiores y axilares normales. Estructura ósea sin lesiones.

Impresión:
Derrame pleural bilateral de moderado.